HALLAZGOS: Árbol traqueo-bronquial principal permeable. Persisten las atelectasias pasivas bilaterales, completa del lóbulo inferior izquierdo y subsegmentarias de los segmentos basales derechos y de la língula. Moderado derrame pleural bilateral, con componente intracisural en ambos, de similar cuantía respecto a estudio previo. No se observan imágenes de condensación, nódulos sospechosos ni neumotórax. Aumento de tamaño de las cavidades cardíacas. Calcificaciones de arterias coronarias. Leve derrame y engrosamiento pericárdico, sin cambios. Grandes vasos mediastínicos de trayecto normal. Ateromatosis parcialmente calcificada de la aorta y vasos supraaórticos. Tronco de la arteria pulmonar de 36 mm de diámetro. Catéter venoso central periférico derecho con extremo distal en aurícula derecha. No se observan linfonodos mediastínicos ni axilares aumentados de tamaño. Esqueleto torácico sin lesiones infiltrativas ni traumáticas. Cambios degenerativos de la columna dorsal. Hernia hiatal con ascenso del fondo, cuerpo y antro gástrico. Estómago no distendido, con adecuado realce parietal. Sonda enteral con extremo distal infradiafragmático. Edema del tejido celular subcutáneo del tórax.
IMPRESIÓN DIAGNÓSTICA: Gran hernia hiatal, sin signos de complicación. Moderado derrame pleural bilateral, similar a estudio previo. Atelectasia completa del lóbulo inferior izquierdo y subsegmentarias basales derechas y lingular, sin cambios. Cardiomegalia. Signos de pericarditis, y leve derrame pericárdico. Dilatación del tronco de la arteria pulmonar. Ateromatosis aortocoronaria y de vasos supraaórticos.